Tomografía computada de tórax
Hallazgos: A nivel de T9 - T10 en la unión toracoabdominal se identifica un aneurisma parcialmente trombosado asociada a placas ateromatosas mixtas con un diámetro máximo de 47 mm. A nivel de la unión toracoabdominal se observa un segundo aneurisma parcialmente trombosado con un diámetro máximo de 57 mm. En el aspecto inferior y lateral del arco aórtico se identifica una saliente de perfil adyacente a placas ateromatosas calcificadas sugiriendo una úlcera penetrante, no asociada a hematoma.. Extensa ateromatosis aortocoronaria y de vasos supraaórticos. Medidas de la aorta: Anillo valvular aórtico: 24 mm Porción sinusal: 37 mm Unión sino-tubular: 28 mm. Aorta ascendente proximal 30 mm Aorta ascendente distal 31 mm. Arco aórtico: 34 mm. Istmo 28 mm. El tronco de la arteria pulmonar mide 28 mm de diámetro. Corazón de tamaño normal, con hipertrofia de las paredes ventriculares izquierdas. No se observan linfonodos mediastínicos mayores de 10 mm. Superficies pleurales y pericardio sin alteraciones. Árbol traqueo-bronquial principal permeable. Pulmones sin imágenes de condensación ni nódulos sospechosos. Leve enfisema paraseptal y centrolobulillar, de predominio lóbulos superiores. Atelectasias lineales subsegmentarias basales Esqueleto torácico sin lesiones traumáticas ni destructivas.
Impresión: Aneurismas parcialmente trombosados en las ubicaciones descritas. Úlcera penetrante de la aorta torácica, no asociada a hematoma. Ateromatosis aortocoronaria y de vasos supraaórticos. Cardiomegalia a expensas del VI. Enfisema pulmonar leve. Atelectasias subsegmentarias basales.